TC DE TÓRAX
DESCRIPCIÓN DE HALLAZGOS: Aorta torácica permeable y de calibre conservado, sin imágenes parietales espontáneamente hiperdensas ni flap de disección, presenta placas de ateroma calcificada parietales con compromiso leve de aorta ascendente y arco, así como en troncos supraaórticos. Origen de los troncos supraaórticos, tronco celiaco, arteria mesentérica superior y arterias renales permeables. Arterias mamarias internas permeables en todo su trayecto. Signos de cirugía de revascularización miocárdica con puentes aorto-coronarios a arteria coronaria derecha y arteria circunfleja, que no muestran representación tras la administración de medio de contraste. Puente intramiocárdico de arteria descendente anterior en el septo interventricular, mayor de 5 mm de profundidad. Arteria pulmonar aumentada de calibre hasta 30 mm. Corazón de tamaño conservado. Extensas calcificaciones en arterias coronarias. Calcificaciones en el pericardio a izquierda, donde se encuentra en íntimo contacto con la pared del VI. Adelgazamiento y foco lineal hipodenso del miocardio en pared inferolateral del VI. Linfonodos periesofágicos, subcarinales e hiliares bilaterales de hasta 14 mm. Vía aérea principal permeable. Pulmón derecho disminuido de volumen con ascenso del hemidiafragma ipsilateral. No se observa focos de condensación. Engrosamiento del intersticio axial bilateral. Tenues opacidades pulmonares bilaterales en vidrio esmerilado. Engrosamiento pleural difuso a derecha, con algunas calcificaciones y derrame laminar. No se observa neumotórax. Esternotomía consolidada, con asas de alambre, los dos primeros fracturados. Existe una interfase adiposa conservada en situación retroesternal, una fina rama marginal de arteria coronaria derecha en estrecho contacto con 3er asa.
IMPRESIÓN: Ateromatosis cálcica aórtica, de troncos supraaórticos y de arterias coronarias, con bypass aorto-coronarios ocluidos. Secuelas de infarto miocárdico inferolateral del VI. Calcificaciones pericárdicas. Engrosamiento pleural y derrame laminar a derecha, de aspecto residual. Signos de edema intersticial pulmonar bilateral.